Informe de TC de tórax
Hallazgos: Adecuada opacificación de la arteria pulmonar y de sus ramas principales. No identifico defectos de llene en el árbol arterial pulmonar sugerentes de tromboembolismo. Corazón de tamaño global conservado, con dilatación ventricular derecha. Calcificaciones en vasos coronarios. Tronco de la arteria pulmonar de calibre normal, mide 22 mm. Aorta torácica elongada, con ateromatosis mixta. Similares hallazgos se observan en troncos vasculares supraaórticos. Pericardio fino, sin derrame. No se observa derrame pleural. Vía aérea central principal permeable. Secreciones en el bronquio fuente izquierdo. Engrosamiento difuso bronquial bilateral, imágenes de impactación mucosa, particularmente en segmentos basales posteriores izquierdos. Bronquiectasias cilíndricas en lóbulo superior derecho y en segmento superior del lóbulo inferior derecho. Algunas bronquiectasias quísticas basales mediales del lóbulo inferior derecho. Pulmones poco insuflados con patrón de atenuación inhomogéneo, hallazgos que puede estar en contexto de enfermedad de la vía aérea. Enfisema pulmonar centroacinar Imágenes de relleno alveolar en segmento superior de lóbulo inferior derecho. Nódulo sólido de 5 mm en lóbulo superior derecho (imagen 154). Reticulo bilateral de predominio periférico, algo mayor en lóbulos superiores, inespecífico. No identifico adenopatías mediastínicas. No observo lesiones agresivas en esqueleto torácico. Severa cifosis dorsal y cambios degenerativos de la columna dorsal.
Impresión: Estudio sin evidencias de tromboembolismo pulmonar. Imágenes de relleno alveolar en lóbulo inferior derecho, de aspecto inflamatorio infeccioso. Ateromatosis aortocoronaria y de vasos supraaórticos. Bronquiectasias y cambios inflamatorios que pudieran estar en contexto de enfermedad de la vía aérea. Enfisema centroacinar, Nódulo pulmonar derecho, inespecífico.